TOMOGRAFÍA COMPUTADA DE TÓRAX
HALLAZGOS: Tráquea y bronquios principales permeables, con tubo endotraqueal cuyo extremo distal se encuentra a 32 mm de la carina. Persistencia del extenso compromiso parenquimatoso pulmonar bilateral multifocal, de predominio inferior. Comparativamente con el estudio previo destaca una leve mejoría global del cuadro actual, caracterizada por menor densidad y extensión de los focos de condensación y vidrio esmerilado. Pequeña excavación de una condensación del segmento posterior del lóbulo superior derecho y otra en el lóbulo superior derecho no mayores de 10 mm. Leve engrosamiento de septos interlobulillares en las regiones superiores. Leve derrame pleural derecho sin signos de loculación. Derrame pleural marginal izquierdo. Corazón de tamaño normal, con ateromatosis de vasos coronarios. Grandes vasos mediastínicos de calibre y trayecto normales, con ateromatosis aórtica y de vasos supraaórticos. Tronco de la arteria pulmonar de 30 mm. La vía venosa subclavia y vena cava superior y la vía venosa yugular con extremo en tronco venoso braquiocefálico derecho. Adenopatías mediastínicas parcialmente calcificadas, sin cambios significativos. Sonda enteral avanzada abdomen. No se identifican lesiones óseas traumáticas ni destructivas. Se ha instalado un catéter venoso de inserción periférica izquierda con extremo distal en vena cava superior. Se ha retirado el catéter venoso central derecho. Sonda enteral con extremo distal infradiafragmático, sin cambios.
IMPRESIÓN DIAGNÓSTICA: Neumonía bilateral multifocal, con una leve disminución de densidad y extensión de los focos de condensación. Pequeña excavación en condensaciones del lado derecho. Leve derrame pleural derecho y marginal izquierdo.